Hallazgos:
Árbol traqueo bronquial permeable. Pulmones adecuadamente insuflados. Nódulo no calcificado de 5 mm en LII (imagen 115). Nódulo calcificado en LSI de 4 mm (imagen 71). Enfisema pulmonar leve, heterogéneo, de predominio en lóbulos superiores. Opacidades reticulares de predominio basal, sin panalización. Placa pleural calcificada de 10 mm a derecha. No se observa derrame pleural. Linfonodos hiliares bilaterales parcialmente calcificados. Grandes vasos del mediastino de trayecto y calibre normal. Corazón de tamaño normal. Pequeñas calcificaciones del bazo. Nódulo suprarrenal derecho de 20 mm, densidad de - 4 UA, compatible con adenoma. Linfonodo portocavo parcialmente calcificado.

Impresión:
Nódulo pulmonar LII de aspecto indeterminado. Múltiples granulomas calcificados pulmonares, en el bazo, y ganglios hiliares bilaterales calcificados, compatible con enfermedad granulomatosa antigua. Enfisema pulmonar leve, asociado a discreta fibrosis basal. Adenoma suprarrenal derecho.